TOMOGRAFÍA COMPUTADA DE TÓRAX

HALLAZGOS:
Tráquea y bronquios permeables, de calibre conservado. Bandas atelectásicas basales bilaterales. No se observan focos de condensación ni nódulos sospechosos. No se observa derrame pleural. Grandes vasos de trayecto y calibre conservado. Corazón de tamaño normal. Pericardio sin alteraciones. Hernia hiatal por deslizamiento. Lesiones óseas de aspecto metastásico en columna vertebral y en escápula derecha, destacando una ubicada en la novena vértebra que compromete el cuerpo y el pedículo derecho y se extiende hacia el canal raquídeo con masa de partes blandas.

IMPRESIÓN:
Hernia hiatal. Lesiones óseas metastásicas.